TC de tórax

Hallazgos:
Árbol traqueo-bronquial principal permeable. Pulmones sin imágenes de condensación. Nódulo de 3 mm en vidrio esmerilado en el segmento apical del lóbulo superior derecho, inespecífico. Superficies pleurales y pericardio sin alteraciones. Corazón de tamaño normal. Grandes vasos mediastínicos de trayecto y calibre normales. No se observan linfonodos mediastínicos aumentados de tamaño. Esqueleto torácico sin lesiones traumáticas. Pequeña imagen nodular esclerótica de 4 mm en el cuerpo vertebral de T3, inespecífica, posiblemente corresponda a foco de enostosis.

Impresión diagnóstica:
Examen sin hallazgos significativos.